Hallazgos:
Examen limitado por artefacto de movimiento respiratorio. Árbol traqueo- bronquial principal permeable. Tubo endotraqueal a 25 mm de la carina. Atelectasia completa de los lóbulos inferiores, con obstrucción casi completa del bronquio lobar inferior derecho y bronquios segmentarios basales bilaterales. Focos de condensación - atelectasia en lóbulo medio y regiones posteriores de los lóbulos superiores. No se observan imágenes de condensación ni nódulos. Derrame pleural laminar bilateral. Corazón de tamaño normal. No se observa derrame pericárdico. Grandes vasos mediastínicos de calibre y trayecto normales. Catéteres venosos centrales yugulares con extremos en vena cava superior. No se observan linfonodos aumentados de tamaño. Esqueleto torácico sin lesiones de aspecto agresivo. Sonda enteral avanzada a abdomen. Disminución difusa de la densidad hepática, compatible con esteatosis.

Impresión:
Focos de condensación y atelectasia bilaterales, con obstrucción bronquial, posiblemente por secreciones en lóbulos inferiores. Derrame pleural laminar bilateral.